Informe de TC de tórax

Hallazgos:
Árbol traqueo-bronquial principal permeable. Pulmones sin imágenes de condensación ni nódulos sospechosos. Moderada cantidad de enfisema pulmonar septal y centrolobulillar, predominantemente este último, mayor en los lóbulos superiores de ambos pulmones. Escasas atelectasias subsegmentarias bibasales. Tenue vidrio esmerilado parchado distribiudo en forma difusa en ambos ulmones. Superficies pleurales y pericardio sin alteraciones. Corazón de tamaño normal. Ateromatosis cálcica coronaria. Grandes vasos mediastínicos de trayecto y calibre normales. Leve ateromatosis cálcica aórtica. No se observan linfonodos mediastínicos aumentados de tamaño. Esqueleto torácico sin lesiones.

Impresión diagnóstica:
Enfisema pulmonar bilateral, de predominio centrolobulillar. Enfermedad pulmonar relacionada al tabaco. Escasas atelectasias subsegmentarias bibasales. Ateromatosis cálcica aortocoronaria.